Hallazgos: Arbol traqueobronquial principal permeable. No se observa focos de condensación ni nódulos pulmonares mayores a 3 mm. Superficies pleurales y pericárdicas sin alteraciones. No hay derrame pleural. Grandes vasos mediastínicos de trayecto conservado. Tronco de la arteria pulmonar mide 31 mm., aorta ascendente 39 y aorta descendente 28 mm. Calcificaciones escasa en el cayado aórtico. Corazón aumentado de tamaño a expensas principalmente de la aurícula izquierda. Presenta calcificaciones en la válvula aórtica. Linfonodos paratraqueal derecho de 7 mm. al igual que prevascular. Espondilosis dorsal.
Impresión: Cardiomegalia dependiente de cavidades izquierdas, particularmente la auricula. Dilatación del tronco de la arteria pulmonar sugerente de hipertensión pulmonar. Valvulopatía aórtica. Espondilosis dorsal.